Tomografía computada de tórax

Hallazgos:
Vía aérea principal permeable. Leve engrosamiento difuso traqueobronquial. Persisten los engrosamientos pleuroparenquimatosos con bronquiectasias por tracción apicales bilaterales y en segmento superior del LID asociados nódulos calcificados compatibles con broncoceles y disminución de volumen pulmonar, que no muestran variaciones significativas. Enfisema pulmonar paraseptal sustancial y trazas de enfisema centrolobulillar. No han aparecido nódulos sospechosos ni focos de condensación. Superficies pleurales y pericardio sin alteraciones. Grandes vasos mediastínicos de trayecto y calibre conservado. Arteria vertebral izquierda de origen en cayado aórtico como variante anatómica. Placas de ateroma parietales aórticas parcialmente calcificadas, algunas de superficie ulcerada en arco y aorta descendente. Corazón de tamaño normal, calcificaciones coronarias. No se observan linfonodos mediastínicos mayores a 10 mm. Esqueleto torácico sin lesiones de aspecto agresivo ni infitrativo. Prótesis mamarias, sin signos de complicación. Densas calcificaciones mamarias infraprotésicas izquierdas. Quistes renales izquierdos y pequeñas lesiones hipodensas hepáticas, sin cambios.

Impresión:
Secuelas de TBC bilaterales conocidas, sin signos de actividad actual. Enfisema pulmonar. Ateromatosis aórtica y coronaria, con placas ulceradas parietales aórticas.